Descripción de hallazgos:
Aorta torácica de calibre y trayecto conservados en todos sus segmentos. Placas ateromatosas hipodensas en aorta ascendente, arco y porción descendente, en algunos segmentos prácticamente concéntricas y parcialmente calcificadas. Cambios postquirúrgicos de cirugía de revascularización miocárdica, con LIMA- DA e Injerto Aorta - Circunfleja permeables. Injerto de revascularización aorta - CD falta de representación del medio de contraste que sugiere una oclusión del by-pass a este nivel. Tronco braquiocefálico y arterias subclavias permeables, de calibre normal. Presentan placas ateromatosas hipodensas con algunas calcificaciones en arterias subclavias, y estenosis significativas. Marcado tortuosidad de ambas arterias carótidas comunes, las cuales presentan placas hipodensas, sin identificar estenosis relevantes. Medidas de la aorta según segmentos. Segmento Medida (mm) Anillo valvular aórtico 27mm x 24 mm Porción sinusal 37 mm Unión sino-tubular 31mm Aorta ascendente proximal 36mm Aorta ascendente distal 37 mm Arco aórtico distal 34mm Istmo 32mm Aorta descendente 29 mm Aorta descendente supradiafragmática 29 mm Tronco de la arteria pulmonar de 27 mm de diámetro. Corazón aumentado de tamaño. Signos de hipertrofia ventricular izquierda. La pared septal mide hasta 16 mm. Calcificaciones en vasos coronarios y en plano valvular aórtico. Adenopatía en espacio prevascular, inespecífica. Restantes linfonodos mediastínicos miden menos de 10 mm. Pericardio sin alteraciones. No se observa derrame pleural. Árbol traqueo-bronquial principal permeable. Engrosamiento bronquial difuso. No se observan imágenes de condensación ni nódulos sospechoso mayores de 5 mm.. Opacidades lineales reticulares bilaterales de predominio periférico y subpleural, con mayor compromiso de las bases pulmonares, asociadas a la presencia de vidrio esmerilado y bronquiectasias por tracción. Escasas imágenes quísticas subpleurales. Leve enfisema pulmonar. Esqueleto torácico sin lesiones de aspecto destructiva ni infiltrativo. Clips quirúrgicos en mediastino y sutura de esternotomía línea media. Aumento de tamaño de la glándula tiroides, de predominio a izquierda.

Impresión:
Ateromatosis aortocoronaria y de vasos supraaórticos. Cambios postquirúrgicos de cirugía de revascularización. Cardiomegalia, con signos de hipertrofia ventricular izquierda. Signos de enfermedad intersticial difusa con elementos de fibrosis. Leve enfisema pulmonar. Bocio.